TC de tórax
Hallazgos: Árbol traqueobronquial principal permeable. La pequeña opacidad nodular en vidrio esmerilado del lóbulo inferior izquierdo, actualmente es de menor densidad y menos definida, resolviéndose parcialmente. El resto de los pequeños nódulos pulmonares bilaterales, se observan estables en número, tamaño y características respecto estudio previo. No se identifican focos de condensación. Superficies pleurales y pericardio sin alteraciones. Corazón de tamaño normal. Grandes vasos mediastínicos de calibre y trayecto conservado. Calcificaciones en región sinusal aórtica y en el arco. Calcificaciones en vasos coronarios y supraaórticos. Reservorio en pared torácica superior derecha y catéter con su extremo distal en aurícula derecha. No se identifican adenopatías mediastínicas. Pequeña hernia hiatal por deslizamiento. Esqueleto óseo torácico sin lesiones de aspecto agresivo.
Impresión: Pequeños nódulos pulmonares estables número y tamaño. Resolución parcial de una opacidad nodular en vidrio esmerilado del lóbulo inferior izquierdo. Ateromatosis aórtica, coronaria y de vasos supraaórticos.